Tomografía computada de tórax
Hallazgos: Tráquea y bronquios principales permeables. No se observa foco de condensación. Bandas atelectásicas en los segmentos basales de los lóbulos inferiores. Nódulo pulmonar paracisural de 4 mm en el segmento medial del lóbulo medio. No se observa neumotórax ni derrame pleural. Grandes vasos mediastínicos de trayecto y calibre normales, con algunas placas de ateromas calcificadas en la aorta. Corazón de tamaño normal. No se observa linfonodos mediastínicos aumentados de tamaño.
Impresión: Bandas atelectásicas en lóbulos inferiores. Nódulo pulmonar derecho de naturaleza indeterminada. Ateromatosis cálcica aórtica.